Informe de TC de tórax

Hallazgos:
Pequeños nódulos traqueales calcificados, sin cambios en los controles y sin estenosis asociada (traqueopatía osteocondroplástica). No se observan focos de condensación ni nódulos sospechosos. No se observa derrame pleural. Aterosclerosis aórtica y coronaria. Arteria pulmonar de calibre conservado. Corazón de tamaño normal. No se observan adenopatías hiliares o mediastínicas. Estructura ósea sin lesiones.

Impresión:
Examen sin hallazgos sugerentes de diseminación de su enfermedad en el tórax.